TC de tórax
Hallazgos: Árbol traqueo-bronquial principal permeable. Escasas secreciones traqueobronquiales. Pequeños divertículos traqueales posterolaterales derechos. Pulmones sin imágenes de condensación. Nódulo de 5 mm en lóbulo medio, sin cambios. Nódulo calcificado benigno de 6 mm del lóbulo superior izquierdo. En ambas bases persisten las áreas parcheadas y confluentes de atenuación en vidrio esmerilado, de predominio periférico asociado a algunos quistes de pared irregular y que han aumentado en densidad y mínimamente en extensión. No observo panalización. Persiste el moderado enfisema paraseptal y centrolobulillar, de predominio periférico posterior y en región apical; con presencia de bulas bilaterales, con una bula de mayor tamaño a izquierda de hasta 38 mm. Superficies pleurales sin alteraciones. Corazón de tamaño normal. No se observa derrame pericárdico. Grandes vasos mediastínicos de trayecto y calibre normales. Placas calcificadas parietales en aorta. No se observan linfonodos mediastínicos aumentados de tamaño. Esqueleto torácico sin lesiones traumáticas ni destructivas, con cambios degenerativos multisegmentarios. Contenido denso intravesical, que puede corresponder a litiasis o barro biliar.
Impresión diagnóstica: Moderado enfisema pulmonar. Enfermedad pulmonar difusa compatible con neumonía intersticial descamativa relacionada al tabaco (DIP) , que al comparar con estudio previo muestra discreta progresión. Ateromatosis aórtica. Contenido denso en vesícula biliar, que podría corresponder a litiasis. Puede ser mejor caracterizado con ecografía.